Tomografía computada de tórax
Hallazgos: Árbol traqueo-bronquial principal permeable. No se observan imágenes de condensación. Nódulo de 4 mm en el segmento superior del lóbulo inferior izquierdo, sin cambios significativos respecto a examen previo. Nódulos pulmonares subpleurales de hasta 4 mm en los segmentos posterior del LSD, basal posterior del LID, posterior del LSI y basal lateral del LII, los cuales no presentan cambios respecto al examen previo. No se observan linfonodos mediastínicos aumentados de tamaño. Corazón de tamaño normal. Pericardio sin alteraciones. Grandes vasos mediastínicos de trayecto y calibre normales. No se observa derrame pleural. Esqueleto torácico normal.
Impresión diagnóstica: Control de nódulos pulmonares, sin cambios respecto a examen previo.